Tomografía computada de tórax
Hallazgos: Arbol tráqueo bronquial principal permeable. En el parénquima pulmonar persisten numerosos nódulos los que han aumentado de tamaño, se comparan los siguientes nódulos. Segmento posterior del lóbulo superior derecho, actual 29 mm., anterior 22 mm. Superior del lóbulo inferior derecho actual 11 mm. anterior 9 mm. Cisural derecho actual 12 mm., anterior 9.3 mm. Medial del lóbulo medio actual 12 mm., anterior 8.8 mm. Lateral del lóbulo inferior izquierdo actual 7 mm., anterior 6.9 mm. Anterior del lóbulo superior izquierdo actual 6 mm., anterior 3.4 mm. Elevación del hemidiafragma derecho por hepatomegalia, con atelectasia basal asociada. No hay derrame pleural ni pericárdico. En el mediastino no se demostró adenopatías. No observo lesiones óseas.
Impresión diagnóstica: Control de neoplasia diseminada, aumento de tamaño de implantes secundarios pulmonares al comparar con estudio previo.